Tomografía computada de tórax

Hallazgos:
Venas yugulares, subclavias, troncos braquiocefálicos y vena cava superior permeable y de calibre conservado. Catéter venoso en aurícula derecha. Vena cava inferior intratorácica permeable. Corazón sin cambios, sin trombos en su interior. Aorta torácica y arteria pulmonar de calibre conservado. No se observan signos sugerentes de tromboembolismo pulmonar. Nódulos y masas pulmonares descritos previamente sin cambios significativos. Adenopatías mediastínicas e hiliares bilaterales. Leve derrame pleural izquierdo.